Informe de TC de tórax
Descripción de hallazgos: Artefactos por movimiento que deterioran la calidad de la imagen. Árbol tráqueo bronquial principal permeable. Aorta elongada, de calibre normal, con placas de ateroma calcificadas en arco aórtico. Vasos supraórticos de trayecto y calibre normal. Arteria pulmonar de 27 mm. de diámetro a nivel de la bifurcación. Pulmones hipoinsuflados, se observan áreas parchadas de vidrio esmerilado en forma bilateral determinadas por hipoinsuflación. No se observan imágenes de condensación. Nódulo de 4 mm de bodes poligonales en segmento posterior del LSD, sugerente de impactación mucosa bronquial. No se observan adenopatías mediastínicas aumentadas de tamaño. Linfonodo calcificado de 14 mm paratraqueal derecho. No se observa derrame pleural. Corazón de tamaño normal. Pequeña hernia diafragmática posterior bilateral. En cortes abdominales se ve vesícula biliar pequeña y llena de cálculos y un nódulo graso en el riñón izquierdo de 8 mm.
Impresión: Nódulo pulmonar de aspecto benigno. Colelitiasis. Angiomilipoma renal izquierdo.